Informe de TC de tórax

Hallazgos:
Examen técnicamente adecuado, con buena opacificación de la arteria pulmonar y sus ramas. No se observan defectos de llene endovasculares en el árbol arterial pulmonar compatibles con trombos. Tronco de la arteria pulmonar de 25 mm de diámetro. Relación VD/VI < 1. Grandes vasos mediastínicos sin alteraciones. Árbol traqueo-bronquial principal permeable. No se observan focos de condensación. Pequeñas bandas de aspecto atelectásico subsegmentarias basales izquierdas. Linfonodos mediastínicos de tamaño normal. Superficies pleurales y pericardio sin alteraciones. Corazón de tamaño normal.

Impresión:
Examen sin signos actuales de tromboembolismo pulmonar. Pequeñas bandas de aspecto atelectásico subsegmentarias basales izquierdas.